Tomografía computada de tórax

Descripción de hallazgos:
Examen limitado técnicamente por artefacto de movimiento respiratorio. Árbol traqueo-bronquial principal permeable. No se observa nódulos pulmonares sospechosos ni focos de condensación. Leve engrosamiento septal bilateral. Leve derrame pleural bilateral, mayor a derecha, asociado a atelectasia pasiva de los segmentos basales posteriores. Corazón de tamaño normal. No se observa derrame pericárdico. Ateromatosis cálcica de arterias coronarias Grandes vasos mediastínicos de trayecto y calibre normales. Tronco de la arteria pulmonar mide 29 mm. Ateromatosis de vasos supraaórticos y de la aorta. Linfonodos paratraqueales superiores e inferiores derechos aumentados de tamaño, de hasta 14 mm de diámetro menor. Esqueleto torácico sin lesiones traumáticas ni infiltrativas. Suturas metálicas de esternotomía media, sin signos de fracturas. Ascitis perihepatica y esplénica moderada.

Impresión:
Leve derrame pleural bilateral. Adenopatías mediastínicas. Ateromatosis coronaria y aortica. Ascitis moderada.